Informe de TC de tórax

Hallazgos:
Tráquea disminuida de calibre por adquisición en espiración, se ve permeable al igual que los bronquios principales. Ocupación por material hipodenso de bronquios segmentarios basales a izquierda. Derrame pleural bilateral que alcanza un espesor de 5 cm. a derecha y 2.5 cm. a izquierda, no se observa áreas de loculación en este estudio no contrastado. Determina atelectasia pasiva de ambos lóbulos inferiores. El pulmón expandido muestra algunos focos peribronquiales en vidrio esmerilado y área de consolidación central en el lóbulo superior izquierdo. Vía venosa central por vía derecha, con extremo a nivel de aurícula y ventrículos derechos. La arteria pulmonar de calibre normal. Ganglio calcificado en el mediastino, adenopatías subcarinales y para-traqueales. Abundantes adenopatías axilares bilaterales. Edema difuso del tejido celular subcutáneo y mediastínico. Incremento difuso de la densidad ósea en el esqueleto axial.

Impresión:
Derrame bilateral, atelectasia de ambos lóbulos inferiores. Focos de consolidación en lóbulo superior. Anasarca. Adenopatías mediastínicas. Alteración difusa de la densidad del hueso.